Tomografía computada de tórax

Descripción de hallazgos:
Cambios post quirúrgicos traqueales caracterizados por resección traqueal e instalación de cánula de traqueostomía inmediatamente distal al área de estenosis previamente descrita. La cánula endotraqueal se encuentra permeable, con extremo distal a 34 mm de la carina y algunas secreciones en el lumen traqueal. Hacia distal la vía aérea se encuentra permeable. El compromiso pulmonar difuso caracterizado por densidades reticulares, bronquiolectasias y discreta distosión de la arquitectura pulmonar no presenta variaciones. No se observan focos de condensación ni nódulos sospechosos. Superficies pleurales y pericardio sin alteraciones. Corazón de tamaño normal, con calcificaciones coronarias. Aorta torácica de calibre normal. Leve ateromatosis cálcica en arco aórtico. Tronco de la arteria pulmonar de 30 mm de diámetro. Linfonodos mediastínicos e hiliares de tamaño conservado. Fracturas las derechas y del cuerpo esternal ya conocidas.

Impresión:
Cambios post quirúrgicos traqueales y cánula de traqueostomía sin signos de complicación. Patrón pulmonar intersticial difuso con discreta distorsión de la arquitectura pulmonar, sin cambios. Resto del estudio sin cambios.